TOMOGRAFÍA COMPUTADA DE TÓRAX
HALLAZGOS: Examen técnicamente adecuado, con buena opacificación de la arteria pulmonar y sus ramas. No se observan defectos de llene endovasculares en el árbol arterial pulmonar compatibles con trombos. Tronco de la arteria pulmonar de 28 mm de diámetro. Relación VD/VI < 1. Ambos valores en rango normal. Corazón aumentado de tamaño en forma global. Grandes vasos mediastínicos de disposición normal. Adenopatía pretraqueal de 10mm Sonda marcapasos con extremo distal en ventrículo derecho. No hay derrame pericárdico. Leve cantidad de derrame pleural , laminar a derecha y algo mayor a izquierda. Árbol traqueo-bronquial principal permeable. Pequeñas condensaciones periféricas de los segmentos posterior del lóbulo superior derecho, del lóbulo medio, del segmento basal posterior del lóbulo inferior a derecha, del segmento ápicoposterior del lóbulo superior izquierdo, de la língula y de segmento basal posterior del lóbulo inferior izquierdo. Opacidades alveolares e imágenes de árbol en brote del segmento basal anterior del lóbulo inferior derecho. Nódulo de 7mm en segmento basal posterior izquierdo Espondilosis dorsal.
IMPRESIÓN: Examen sin evidencias de tromboembolismo pulmonar. Los hallazgos descritos en parénquima pulmonar son inespecíficos, correlacionar con clínica. Adenopatía pretraqueal.